TC de tórax
Descripción de hallazgos: Vía aérea mayor permeable. Campos pulmonares sin focos de condensación. Opacidades lineales de aspecto atelectásico posteriores bilaterales. No se observa derrame pleural ni neumotórax. No se observan defectos de llene el territorio vascular pulmonar que sugieran trombos. El tronco de la arteria pulmonar de calibre normal Silueta cardíaca de tamaño normal. La relación VD - VI es menor de 1. Aorta torácica de trayecto y calibre conservado. No se observan adenopatías hiliares o mediastínicas. Esqueleto torácico sin lesiones traumáticas ni osteolíticas.
Impresión diagnóstica: Examen sin hallazgos sugerentes tromboembolismo pulmonar.